Tomografía computada de tórax
Hallazgos: Árbol tráqueo-bronquial principal permeable. Grandes vasos mediastínicos de trayecto y calibre normal. Pulmones bien insuflados, sin sombras de condensación. Nódulos pulmonares completamente calcificados en el pulmón derecho. Pequeños nódulos pulmonares bilaterales menores de 4 mm. Nódulo de 5 mm en el segmento basal posterior del lóbulo inferior derecho. No se observa derrame pleural. No se observa linfonodos mediastínicos aumentados de tamaño. Corazón de tamaño normal. Calcificación del anillo valvular aórtico. Ateromatosis cálcica de la aorta. Lesión focal hepática de 10 mm, posiblemente un quiste.
Impresión diagnóstica: Nódulos pulmonares bilaterales de naturaleza indeterminada. Se sugiere control en 1 año. Calcificación valvular aórtica. Ateromatosis aórtica.